Informe de TC de tórax

Hallazgos:
Vía aérea principal permeable. Persiste una alteración difusa de la densidad pulmonar bilateral, con opacidades reticulares finas y discreto engrosamiento septal, que no ha variado significativamente respecto a estudios previos. Los múltiples nódulos pulmonares espiculados bilaterales tampoco muestran cambios significativos en número ni tamaño. No se observa derrame pleural. Grandes vasos mediastínicos de calibre normal. Corazón de tamaño normal. Linfonodos mediastínicos de tamaño normal.

Impresión:
Control de neoplasia pulmonar diseminada, sin variaciones significativas respecto a estudio previo.